INFORME DE TC DE TÓRAX
HALLAZGOS: Examen pulmonar limitado por artefactos de movimiento respiratorio especialmente relevante en las bases Árbol traqueo-bronquial principal permeable. Opacidades en vidrio esmerilado de distribución central y periférica que compromete los lóbulos superiores, con mayor compromiso del lóbulo superior derecho. No se observan focos de condensación. Tenue retículo periférico en lóbulo medio, língula y lóbulos inferiores, asociado a algunas bronquiectasias por tracción más evidente en lóbulo medio. No se observa panal. La valoración de una enfermedad intersticial es limitada debido a los artefactos de movimiento. Enfisema centrolobulillar aislado. Superficies pleurales y el pericardio sin alteraciones. Grandes vasos mediastínicos de trayecto y calibre normales. Placas calcificadas aisladas en aorta torácica. Linfonodos mediastínicos de tamaño normal. Fractura de aspecto antiguo de clavícula izquierda. Leve acuñamiento de T11.
IMPRESIÓN: Patrón de vidrio esmerilado bilateral que en el contexto agudo sugiere un compromiso infeccioso (incluye la posibilidad de un pneumocystis) o eventualmente exacerbación de una enfermedad intersticial dado que se observan algunos elementos que plantean la posibilidad de una patología intersticial de base. En un contexto subagudo podría mencionarse una forma de presentación de neumonia organizada.